Hallazgos: Examen técnicamente adecuado, con buena opacificación de la arteria pulmonar y sus ramas. No se observan defectos de llene en el árbol arterial pulmonar compatibles con trombos. Tronco de arteria pulmonar de 27 mm de diámetro. Cámaras cardíacas de tamaño conservado, con relación VD/VI menor a 1. Escasas calcificaciones parietales coronarias. Grandes vasos mediastínicos sin alteraciones. No se observan adenopatías mediastínicas. Árbol traqueo-bronquial principal permeable. Múltiples opacidades parcheadas en vidrio esmerilado en todos los lóbulos pulmonares, de distribución principalmente periférica. Superficies pleurales y pericardio sin alteraciones. Esqueleto torácico sin lesiones traumáticas ni destructivas.
Impresión diagnóstica: Examen sin evidencias para tromboembolismo pulmonar. Opacidades pulmonares en vidrio esmerilado compatibles con neumonía COVID 19. Leve ateromatosis coronaria.